Informe de TC de tórax

Hallazgos:
Árbol traqueo-bronquial permeable. Engrosamiento de paredes bronquiales. Pulmones sin imágenes de condensación. Persiste el nódulo de 4 mm en el segmento superior del LII (imagen 195), sin cambios. Persisten sin cambios significativos las tenues densidades micronodulares centrolobulillares de los lóbulos superiores. Superficies pleurales y pericardio sin alteraciones. Corazón de tamaño normal. Grandes vasos mediastínicos de trayecto y calibre normales. Aorta con escasas placas ateromatosas parietales. Como variante anatómica se observa origen de la arteria vertebral izquierda desde el cayado aórtico. No se observan linfonodos medisatinicos mayores a 10 mm. Esqueleto torácico sin lesiones óseas traumáticas ni infiltrativas.

Impresión:
Nódulo pulmonar izquierdo, sin cambios respecto a estudio previo. Ateromatosis aortica.